TC DE TÓRAX
HALLAZGOS: Árbol tráqueo-bronquial principal permeable. Con respecto al examen previo persiste engrosamiento peribroncovascular con múltiples imágenes de condensación bilateral, de predominio periférico y que ha aumentado levemente en relación a estudio previo en la base pulmonar izquierda, donde además se ha agregado derrame pleural de leve a moderada cuantía. Pericardio normal. Corazón aumentado de tamaño. Grandes vasos mediastínicos de trayecto y calibre normal. Ateromatosis con placas calcificadas aórticas y de vasos coronarios. Linfonodos mediastínicos aumentados de tamaño, similares con respecto a estudio previo. Esqueleto torácico sin lesiones traumáticas ni destructivas evidentes.
IMPRESIÓN DIAGNÓSTICA: Persistencia de focos de condensación multifocal y áreas de opacidad en vidrio esmerilado de bilaterales y de distribución periférica que pueden estar en contexto de una neumonia eosinófila crónica o neumonia organizada. El foco de relleno alveolar en el lóbulo inferior izquierdo puede estar en el mismo contexto o corresponder a un cuadro infeccioso agudo agregado. Derrame pleural izquierdo de mayor cuantía que en el estudio anterior. Ateromatosis aórtica y de vasos coronarios.